TOMOGRAFÍA COMPUTADA DE TÓRAX
HALLAZGOS: Árbol traqueo-bronquial principal permeable. No se observan imágenes de condensación ni nódulos sospechosos. Superficies pleurales y pericardio sin alteraciones. Corazón de tamaño normal. Ateromatosis coronaria. Grandes vasos mediastínicos de trayecto y calibre normales. No se observan linfonodos mediastínicos aumentados de tamaño. Nódulos tiroideos bilaterales de hasta 20 mm. Esqueleto torácico sin lesiones traumáticas ni infiltrativas evidentes. Nefrolitiasis derecha no obstructiva de 3 mm.
IMPRESIÓN: Ateromatosis coronaria. Nódulos tiroideos bilaterales. Se sugiere estudio dirigido con ecografía. Nefrolitiasis derecha no obstructiva.